HALLAZGOS:
Tráquea y bronquios permeables. Moderado derrame pleural bilateral, simétrico. Atelectasia pasiva en ambos lóbulos inferiores, asociado al derrame. Moderado ascenso del diafragma, mayor a derecha. Atelectasia en lóbulo medio. No se observan nódulos pulmonares, sospechosos. Grandes vasos del mediastino de trayecto y calibre conservado. Vía venosa con extremo insinuado en aurícula derecha. Corazón de tamaño normal. discreta cantidad de líquido pericárdico. No se observan adenopatías hiliares o mediastínicas. No se observan adenopatías supraclaviculares o axilares. Sonda enteral con un loop en la región inferior del esófago, previo a su ingreso en el estómago.

IMPRESIÓN DIAGNÓSTICA:
Derrame pleural bilateral. Atelectasia en ambos lóbulos inferiores y lóbulo medio.